Tomografía computada de tórax

Hallazgos:
Vía aérea principal permeable. No se observa foco de condensación, ni nódulos sospechosos. Mínimo enfisema centrolobulillar. Tenues opacidades reticulares subpleurales bilaterales de predominio basal, con escasas bronquioloectasias, sugerentes de enfermedad pulmonar intersticial. No se observan engrosamientos ni derrame pleural. Corazón de tamaño normal. Calcificaciones coronarias y stent coronario izquierdo. Grandes vasos del mediastino de calibre normal. Tronco de la arteria pulmonar de 29 mm de diámetro. Ateromatosis cálcica aórtica y de troncos supra aórticos. Adenopatía subaórtica de 13 mm. Algunos linfonodos subcarinales hiliares derechos calcificados. No se observa lesiones infiltrativas en el esqueleto torácico.

Impresión:
Adenopatía mediastínica, inespecífica. Signos de enfermedad pulmonar intersticial con elementos de fibrosis, con patrón de posible UIP. Mínimo enfisema pulmonar. Ateromatosis cálcica aorto coronaria y de troncos supra aórticos.